Tomografía computada de tórax
Descripción de hallazgos: Examen técnicamente adecuado, con buena opacificación de la arteria pulmonar y sus ramas. Defectos de llene bilaterales, excéntricos en ambas arterias pulmonares principales, con extensión hacia las ramas lobares y segmentarias de todos los lóbulos pulmonares, con paso de contraste hacia distal, compatible con trombos agudos. El tronco de la arteria pulmonar mide 23 mm de diámetro. Cámaras cardiacas de tamaño conservado, con relación VD/VI menor a 1. Superficie pericárdica sin alteraciones. Grandes vasos mediastínicos de calibre conservado. Placas de ateroma mixtas en vasos supraaórticos y aorta. No se observan linfonodos mediastínicos ni axilares aumentados de tamaño, solo mayor número de linfonodos axilares izquierdos. No se observa derrame pleural. Árbol traqueo-bronquial principal permeable. Masa parahiliar centrada en el segmento posterior del lóbulo superior derecho, que mide 40 x 29 x 29 mm en sus ejes transverso, antero-posterior y cefalo-caudal respectivamente, en intimo contacto con la cisura mayor y menor. Se observa amputación del bronquio de dicho segmento. Pequeño nódulo satélite de 6 mm. Leve enfisema paraseptal, con una bulla de 18 mm paraaórtica del lóbulo inferior izquierdo. En el esqueleto torácico no se observa lesiones óseas destructivas. Cambios degenerativos dorsales. Hernias diafragmáticas posterolaterales bilaterales de mayor tamaño a derecha, con ascenso de ambos riñones.
Impresión: Tromboembolismo pulmonar agudo bilateral, sin signos de sobrecarga ventricular. Masa parahiliar en el lóbulo superior derecho según lo descrito, de aspecto neoplásica. Enfisema paraseptal. Ateromatosis aortica. Hernias diafragmáticas bilaterales.